Hallazgos:
Adecuada opacificación de la arteria pulmonar y de sus ramas principales hasta ramas segmentarias. No identifico defectos de llene categóricos sugerentes de tromboembolismo pulmonar. En rama para segmento basal posterior izquierdo se aprecia una imagen que impresiona más bien ser por artefacto de flujo y movimiento. Tronco de la arteria pulmonar de 31 mm. Corazón aumentado de tamaño, con signos de dilatación de la aurícula izquierda y posible hipertrofia ventricular izquierda. Pericardio sin derrame. No se observa derrame pleural significativo. Tubo traqueal a 14 mm de la carina, en posición baja. Escasas secreciones en bronquio fuente izquierdo. Disminución de densidad de las opacidades pulmonares bilaterales, predominando en este control el vidrio esmerilado en lóbulos superiores y las imágenes de consolidación hacia ambas bases. La extensión del compromiso parece no haber variado significativamente. Calcificaciones coronarias y aórticas. Líneas venosas centrales derecha e izquierda con extremos distales en aurícula derecha y vena cava superior respectivamente. Sonda enteral avanzada al abdomen. Resto sin cambios.

Impresión:
Estudio sin evidencia de tromboembolismo pulmonar. Control de neumonía COVID-19, con disminución de densidad de las opacidades pulmonares y similar extensión. Tubo traqueal en posición baja. Signos de dilatación auricular izquierda y posible hipertrofia del VI. Ateromatosis aortocoronaria.